TC DE TÓRAX
HALLAZGOS: Vía aérea central permeable. No identifico focos de condensación ni nódulos sospechosos. Enfisema paraseptal en ambos lóbulos superiores, con bulas de hasta 26 mm. Atelectasias subsegmentarias bibasales y finas bandas parenquimatosas periféricas paralelas. Tenue retículo subpleural del lóbulo medio inespecífico. Engrosamiento pleuroparenquimatoso en ambos lóbulos superiores parcialmente calcificado. No se observan derrame pleural. Corazón de tamaño normal, sin derrame pericárdico. Calcificaciones en plano valvular aórtico y anillo mitral. Leve dilatación de la aorta descendente, mide hasta 34 mm. tronco arteria pulmonar mide 35 mm. Ateromatosis aórtica, coronaria y de vasos supraaórticos. No identifico linfonodos mayores a 10 mm. Osteopenia difusa. Múltiples lesiones osteolíticas de bordes delimitados en cuerpos vertebrales torácicos de hasta 17 mm. Reabsorción óseas de aspecto erosivo de articulaciones esterno-claviculares, mayor a derecha. Secuela de fractura del tercer arco costal anterior izquierdo.
IMPRESIÓN: Osteopenia difusa asociada a múltiples lesiones osteolíticas y fenómenos erosivos esterno-claviculares. Estos hallazgos pueden estar en contexto osteodistrofia renal. Enfisema pulmonar. Engrosamientos pleuroparenquimatosos parcialmente calcificados en lóbulos superiores. Leve dilatación de la aorta descendente. Ateromatosis aortocoronaria y supraaórtica. Degeneración cálcica valvular aórtica y mitral.